Tomografía computada de tórax

Hallazgos:
Examen limitado por artefacto de movimiento y adquisición en espiración. Árbol traqueo-bronquial principal permeable. Sonda enteral con extremo distal en el antro gástrico. Focos de condensación en lóbulos inferior y superior derechos, con leve disminución de extensión en el segmento anterior del lóbulo superior. El resto permanece sin cambios significativos. Algunos focos de condensación de menor tamaño en el LII. Derrame pleural bilateral, de mayor cuantía a derecha, de leve menor cuantía que en examen previo. Catéter multipropósito en el espacio pleural derecho basal lateral. El corazón ha aumentado de tamaño respecto a estudios previos. El tronco de la arteria pulmonar mide 31 mm. Placas de ateroma en el arco aórtico y arterias coronarias. Catéter venoso subclavio derecho, con extremo distal en la vena cava superior. Adenopatías hiliares bilaterales y paratraqueales inferiores derechas, sin cambios.. Secuelas traumaticas y postquirúrgicas de la columna dorsal sin variaciones.

Impresión:
Leve disminución del derrame pleural bilateral y del foco de condensación del lóbulo superior derecho. Resto del estudio sin cambios significativos.